Descripción de hallazgos:
Aorta torácica en todos sus segmentos permeable, de trayecto y calibre conservado, sin imágenes sugerentes de disección, lesiones ulceradas ni imágenes hiperdensas en fase no contrastada que sugieran hematomas intramurales. El tronco de la arteria pulmonar mide 31 mm de diámetro. Restantes grandes vasos mediastínicos de trayecto y calibre habitual. Corazón de tamaño normal. No se observa derrame pericárdico. Calcificaciones coronarias. No se observan linfonodos mediastínicos aumentados de tamaño. Árbol traqueobronquial principal permeable. No se observan focos de condensación ni nódulos pulmonares sospechosos o mayores de 5 mm. Sin evidencias de derrame pleural. Hernia hiatal por deslizamiento. Tiroides aumentada de tamaño, con leve extensión intratorácica. Estructura ósea sin lesiones de aspecto agresivo. En las porciones visibles del abdomen se identifica moderada hidronefrosis izquierda, parcialmente caracterizable, con menor concentración del medio de contraste en el parénquima renal.

Impresión:
Estudio de aorta sin hallazgos de significado patológico. Leve dilatación del tronco de la arteria pulmonar. Calcificaciones coronarias. Hernia hiatal por deslizamiento. Bocio. Moderada hidronefrosis izquierda, con riñón parcialmente visualizado, con menor concentración del medio de contraste en el parénquima renal.